TOMOGRAFÍA COMPUTADA DE TÓRAX
HALLAZGOS: Árbol tráqueo-bronquial principal permeable. Ascenso diafragmático izquierdo. Campos pulmonares sin imágenes de condensación. Tenue enfisema de predominio centrolobulillar de predominio en lóbulos superiores. En el segmento posterior del lóbulo superior derecho se identifica una masa de densidad mixta, de bordes espiculados, con broncograma aéreo, de límites mal definidos, de leve mayor tamaño que en examen previo y que mide actualmente 3.5 x 3.3 cm en su eje mayor (medía 3.2 x 3.4 cm). En el segmento lateral del lóbulo medio se aprecia dos nódulos de 2 y 3mm (imágenes 92 y 99). En segmento superior del LII se identifican dos nódulos de 4mm (imagen 76 y 77) y un nódulo de 6mm en la língula (imagen 79). Grandes vasos mediastínicos de trayecto y calibre normal. Como variante anatómica la arteria vertebral izquierda nace del arco aórtico. Ateromatosis aórtica. Múltiples linfonodos a nivel supraclavicular izquierdo, prevasculares, retrotraqueales, paratraqueales superiores e inferiores bilaterales, paraorticos, subcarinales, paraesofágicos, retrocrurales e hiliares bilaterales de hasta 16 mm. No se observa derrame pleural ni pericárdico. Corazón de tamaño normal. Tiroides con parénquima heterogéneo con un nódulo hipodenso derecho de 5mm. Tres imágenes de aspecto quístico renal derecho y una izquierda de hasta 6.5cm. Pequeño foco de enostosis de 4mm en el cuerpo vertebral D5 sin identificarse lesiones destructivas en el esqueleto torácico. Linfonodos retroperitoneales, gastrohepáticos, en el eje celiaco y mesentéricos aumentados de tamaño hasta 18 mm.
IMPRESIÓN DIAGNÓSTICA: Masa pulmonar de aspecto neoplásico en el lóbulo superior derecho de leve mayor tamaño que en estudio previo. Adenopatías mediastínicas, hiliares e intraabdominales bilaterales. Nódulos pulmonares bilaterales de naturaleza indeterminada. Enfisema pulmonar. Ateromatosis cálcica aórtica.